INFORME DE TC DE TÓRAX

HALLAZGOS:
Árbol traqueo-bronquial principal permeable, con cambios post quírúrgicos de lobectomia inferior izquierda, sin lesiones adyacentes al muñón bronquial remanente. Opacidad centrolobulillar en vidrio esmerilado de 5 mm en el segmento apical del LSD (imagen 62), sin cambios. Las opacidades en vidrio esmerilado del LSD y LID descritas en examen previo no se identifican actualmente. No se observa imágenes de condensación. No han aparecido nódulos de carácter sospechoso. Banda cicatricial basal izquierda, sin cambios. Superficies pleurales y pericardio sin alteraciones. Corazón de tamaño aumentado. Grandes vasos mediastínicos de trayecto y calibre normales. No se observa linfonodos mediastínicos aumentados de tamaño. Esqueleto torácico sin lesiones traumáticas ni infiltrativas evidentes. Tornillos en cabeza humeral derecha. Pequeña hernia hiatal por deslizamiento.

IMPRESIÓN:
Examen sin evidencias de diseminación torácica de primario conocido. Resolución del vidrio esmerilado pulmonar derecho. Pequeña hernia hiatal.